INFORME DE TC DE TÓRAX
DESCRIPCIÓN DE HALLAZGOS: Examen técnicamente adecuado, con buena opacificación de la arteria pulmonar y sus ramas. No se observan defectos de llene en el árbol arterial pulmonar compatibles con trombos. Tronco de la arteria pulmonar de 27 mm de diámetro. Cámaras cardiacas de tamaño conservado, con relación VD/VI < 1. No se observa derrame pericárdico. Ateromatosis aórtica y carotídea bilateral. No se observan linfonodos mediastínicos aumentados de tamaño. Derrame pleural bilateral mayor derecha, asociado a atelectasias pasivas en ambas bases. Árbol traqueo-bronquial principal permeable. Bronquiectasias cilíndricas bibasales y leve engrosamiento bronquial. No se identifican focos de condensación ni nódulos sospechosos mayores de 3 mm. Esqueleto torácico sin evidencia de lesiones traumáticas ni destructivas. Lesiones quísticas hepáticas y renal derecha.
IMPRESIÓN DIAGNÓSTICA: Examen sin evidencias de tromboembolismo pulmonar. Ateromatosis aórtica y carotídea. Derrame pleural bilateral mayor a derecha. Bronquiectasias cilíndricas bibasales y leve engrosamiento bronquial.